Descripción de hallazgos:
Vía aérea principal permeable, con algunas secreciones en el lumen de la tráquea proximal. Algunos fenómenos de imputación mucosa en vía aérea distal de la língula. No se observa focos de condensación. Pequeñas bronquiectasias aisladas en segmento anterior del lóbulo superior derecho y segmento medial del lóbulo medio. Pequeños nódulos pulmonares bilaterales, el mayor de 5 mm en el segmento superior del lóbulo inferior derecho, algunos subpleurales y varios de ellos calcificados. No se observa derrame pleural. Engrosamiento pleural con calcificaciones apical bilateral. Grandes vasos mediastínicos de calibre y trayecto conservados. Calcificaciones parietales aórticas y en troncos supraaórticos. Corazón de tamaño normal. Calcificaciones en arterias coronarias. Linfonodos mediastínicos de tamaño normal.

Impresión:
Pequeñas bronquiectasias en lóbulo superior derecho y lóbulo medio. Pequeños nódulos pulmonares bilaterales de naturaleza indeterminada. Engrosamientos pleurales apicales calcificados bilaterales, de aspecto residual. Ateromatosis cálcica aorto-coronaria y de troncos supraaórticos.